Informe de TC de tórax

Hallazgos:
Tráquea y bronquios principales permeables, de calibre normal. Escasas densidades reticulares de predominio subpleural en los segmentos posteriores de ambos lóbulos inferiores y segmento lateral de lóbulo medio asociada a algunas bronquiectasias por tracción, sugerente de fibrosis. No se observa panalización. En los segmentos basales del lobulo inferior derecho se observa algunas áreas de atenuación en vidrio esmerilado, densidades centrolobulillares y septos engrosados. No se observa derrame pleural. Grandes vasos de trayecto normal. La aorta ascendente mide 40 mm. y la descendente 23 mm. El tronco de la arteria pulmonar mide 24 mm. Corazón de tamaño normal. Pericardio sin alteraciones. Aorta con calcificaciones parietales y placas de ateroma no calcificadas. Linfonodo paraaórtico calcificado. Resto de linfonodos mediastínicos hiliares y parietales normales. Esófago torácico dilatado y con contenido líquido en su interior. Esqueleto torácico sin alteraciones.

Impresión diagnóstica:
Escasas imágenes de fibrosis pulmonar cortical en las bases, sin atributos de especificidad. Las opacidades en vidrio esmerilado y septos engrosados pueden traducir un cuadro inflamatorio (se sugiere controlar) Ateromatosis aórtica. Dilatación esofágica.